Informe de TC de tórax
Descripción de hallazgos: Arteria pulmonar y sus ramas lobares y segmentarias permeables, de calibre y trayecto conservados, sin imágenes intraluminales sugerentes de trombos. Aorta de trayecto y calibre normales Cavidades cardíacas de tamaño normal Adenopatias paratraqueales de hasta 17 mm de diâmetro mayor Tráquea y bronquios principales permeables. Foco de relleno alveolar de los segmentos basales del lóbulo inferior derecho Derrame pleural laminar derecho No se observa neumotorax
Impresión: Exámen sin signos actuales de TEP hasta ramas segmentarias. Foco de condensación basal derecho Escasa cantidad de derrame pleural derecho